HALLAZGOS: Arbol traqueo bronquial principal permeable. No se observan focos decondenscipon Los nódulos descritos en el examen previo se encuentran estables. - Nódulo de 4 mm en el segmento superior del lóbulo inferior izquierdo, sin cambios. - Nódulo de 6 mm, subpleural en el segmento basal anerior del lóbulo inferior izquierdo, sin cambios. - Dos nódulos pulmonares en los segmentos basal posterior del lóbulo inferior derecho, menores de 4 mm, sin cambios. No han aparecido nuevos nódulos. Vasos mediastinicos de trayecto y calibre normaless. Cámaras cardiacas de tamaño normal. Algunas placas ateromatosas cálcicas en aorta. No se observa derrame pleural ni pericárdico. Linfonodos mediastínicos, axilares y supraclaviculares de tamaño normal. Pequeño linfonodo hiliar izquierdo de 9 mm, estable respecto a examen anterior.
IMPRESIÓN: Examen sin evidencias recidiva. Nódulos pulmonares estables respecto a examen previo. Ateromatosis aórtica.